Descripción de hallazgos: Pulmones hipoinsuflados y acentuado movimiento respiratorio, lo que limita técnicamente el examen. Árbol tráqueo-bronquial principal permeable. Pequeños focos peribronquiales de condensación en ambos campos y atelectasia parcial de ambos lóbulos inferiores. Derrame pleural bilateral, de leve cuantía a derecha y moderada a izquierda. Linfonodos mediastínicos prominentes, los mayores en localizaciones paratraqueal inferior e hiliar derechas, de 11 y 22 mm respectivamente. Corazón de tamaño conservado. Grandes vasos mediastínicos de trayecto y calibre normales.
Impresión diagnóstica: Condensaciones peribronquiles bilaterales, atelectasia parcial de lóbulos inferiores. Derrame pleural bilateral, de mayor cuantía a izquierda. Adenopatías mediastínicas e hiliares.